TC de tórax
Descripción de hallazgos: Árbol traqueo-bronquial principal permeable. No se observa imágenes de condensación. Engrosamiento septal liso en los lóbulos inferiores. No se observa nódulos pulmonares sospechosos. Leve derrame pleural bilateral, a derecha ubicado en las cisuras. Corazón de tamaño normal. Tronco de la arteria pulmonar mide 30 mm de diámetro. Resto de los vasos mediastínicos de trayecto y calibre conservados. Ateromatosis parcialmente calcificada aórtica y en el origen de los vasos supraaórticos, sin determinar estenosis significativas. Linfonodo paracardíaco derecho de 10 mm. No se observa otros linfonodos mediastínicos mayores a 10 mm. Leve a moderada espondilosis dorsal media. Calcificación del ligamento longitudinal anterior que abarca los cuerpos vertebrales T8-T11.Esqueleto torácico sin lesiones traumáticas ni infiltrativas.
Impresión diagnóstica: Leve derrame pleural bilateral. Signos de edema pulmonar. Pequeña adenopatía paracardíaca derecha. Ateromatosis aórtica. Calcificación de ligamento longitudinal anterior, que podría estar en contexto de un D.I.S.H